TOMOGRAFÍA COMPUTADA DE TÓRAX

HALLAZGOS:
Tráquea y bronquios principales permeables, de calibre normal. Parénquima pulmonar de estructura normal sin focos de condensación No se observa nodulos pulmonares mayores de 3 mm de diametro No se observa derrame pleural. Grandes vasos de trayecto normal. La aorta ascendente mide 27 mm y la descendente 20 mm. El tronco de la arteria pulmonar de calibre normal (25 mm). No se observa defectos de llene sugerentes de trombos. Corazón de tamaño normal. Pericardio sin alteraciones. Linfonodos mediastínicos, hiliares y parietales normales.

IMPRESIÓN DIAGNÓSTICA:
Sin hallazgos patológicos significativos